HALLAZGOS:
Traquea y bronquios principales permeables. Pulmones bien expandidos sin áreas de condensación ni nódulos. No hay adenopatías mediastínicas. Corazón y vasos del mediastino de calibre normal. No hay derrame pleural ni pericárdico. No se demostró lesiones óseas.

IMPRESIÓN:
Sin hallazgos de significado patológico.